TC de tórax
Descripción de hallazgos: Examen técnicamente adecuado, con buena opacificación de la arteria pulmonar y sus ramas. Defectos de llene parciales de la arteria interlobar y rama para el segmento superior del lóbulo inferior derecho y completos de las ramas para todos los segmentos del lóbulo inferior derecho. Tronco de la arteria pulmonar de 24.5 mm de diámetro. Cámaras cardiacas de tamaño conservado, con relación VD/VI < 1. Grandes vasos mediastínicos sin alteraciones. Leve a moderado derrame pericárdico, sin cambios. Leve derrame pleural izquierdo, estable. Adenopatías con centro hipodenso mediastínicas, sin cambios. Moderado derrame pericárdico, sin cambios. Árbol traqueo-bronquial principal permeable. Engrosamiento pleuropulmonar de ambos ápices, mayor la izquierda, y algunos nódulos centrolobulillares sin cambios. Esqueleto torácico sin lesiones destructivas.
Impresión: Tromboembolismo pulmonar lobar inferior derecho, sin signos de sobrecarga ventricular derecha. Resto del estudio sin cambios significativos.